TC DE TÓRAX

DESCRIPCIÓN DE HALLAZGOS:
Árbol traqueo-bronquial principal permeable, con leve engrosamiento parietal bronquial difuso. Resolución de los focos de condensación bilaterales, haciéndose evidentes múltiples nódulos sólidos entre 3 a 10 mm que comprometen todos los lóbulos pulmonares, de distribución aleatoria y de predominio periférico. A modo de ejemplo, el mayor de ellos mide 10 mm y se ubica en el segmento basal lateral del LII (imagen 201); a derecha los de mayor tamaño miden 7 mm ubicados en el segmento basal lateral del LID (imagen 177) y en el segmento superior del LID (imagen 137). No se observa derrame pleural ni neumotórax. Corazón de tamaño normal, sin derrame pericárdico. Calcificación del plano valvular aórtico. Grandes vasos mediastínicos de trayecto y calibre normal. Ateromatosis cálcica aórticas y supraaórtica. Adenopatías paratraqueales superior e inferior derecha de hasta 14 mm y supraclaviculares bilaterales de hasta 11 mm en el eje menor a derecha. Otros linfonodos mediastínicos menores de 10 mm. Mastectomía izquierda con una colección líquida pre pectoral mayor de 17 x 120 x 124 mm en sus diámetros mayores (volumen estimado 131 ml). Nódulo ovalado en el plano subcutáneo anterior a la apófisis xifoides, de mayor tamaño, mide 24 x 20 mm 4 más pequeño de 9 mm en la región dorsal superior, no presente en examen previo. No se observa lesiones óseas de aspecto agresivo evidentes. Fractura por aplastamiento del cuerpo vertebral de T8, sin cambios.

IMPRESIÓN:
Nódulos pulmonares bilaterales compatibles con implantes secundarios. Adenopatías paratraqueales derechas y supraclaviculares. Nódulo subcutáneo pre-xifoideo de mayor tamaño y nódulo subcutáneo dorsal superior de reciente aparición. Colección líquida en la pared torácica izquierda (volumen estimado 131 ml). Ateromatosis aórtica y supraaórtica. Fractura por aplastamiento del cuerpo vertebral T8, sin cambios.